Tomografía computada de tórax

Hallazgos:
Vía aérea central principal permeable. Engrosamiento bronquial difuso con algunas secreciones traqueobronquiales. Bandas pleuro parenquimatosas retráctiles biapicales de predominio izquierdo, asociadas a bronquioloectasias y opacidades nodulares en ambos lóbulos superiores, algunos de estos parcialmente calcificados. También existen otras escasas opacidades nodulares peribronquiales aisladas y en menor cuantía en segmentos superiores de los lóbulos inferiores. El nódulo de mayor tamaño en el segmento apical de lóbulo superior derecho mide 10mm, es irregular, presenta calcificación parcial y se asocia a una banda retráctil periférica. No identifico imágenes condensación ni focos de opacidad en vidrio esmerilado. Grandes vasos del mediastino de calibre conservado. Calcificaciones en aorta descendente y en tronco arterioso braquiocefálico. Pericardio fino, sin derrame. No se observa derrame pleural. Corazón de tamaño normal. Algunas adenopatías subcarinales de hasta 11 mm, inespecíficas. Resto de los linfonodos mediastínicos menores de 10mm. Esqueleto torácico sin lesiones agresivas evidentes. En segmento visibles del abdomen se identifica una lesión hepática hipodensa (- 40 UH) de 42 mm no caracterizable en este estudio no contrastado. Lesión excéntrica cortical renal derecha de 20 mm y con densidad líquida, que puede corresponder a un quiste.

Impresión:
Compromiso pleuro parenquimatoso y nódulos pulmonares parcialmente calcificados pueden estar en contexto de secuelas de enfermedad granulomatosa (TBC). Cambios inflamatorios de la vía aérea. Enfermedad ateromatosa aórtica y de vasos supraaórticos. Lesión hipodensa hepática de naturaleza indeterminada. Considerar estudio dirigido de estimarse necesario.